Hallazgos: Se obtiene contraste adecuado de la arteria pulmonar y sus ramas. No se observa defectos de llene hasta ramas segmentarias. El tronco de la arteria pulmonar discretamente dilatado (3.2 cm). Discreto aumento de tamaño de cámaras cardíacas. Derrame pleural de moderada cuantía a izquierda. Condensación global y disminución de volumen del lóbulo inferior izquierdo. También se observa algunos fenómenos atelectásicos en los segmentos basales del lóbulo inferior derecho. Se observa linfonodos mediastínicos aumentados de tamaño. No observo derrame pericárdico.